Informe de TC de tórax
Antecedentes clínicos: Tromboflebitis migratoria.
Descripción de hallazgos: Tráquea y bronquios permeables, de calibre conservado. Leves cambios cicatriciales en el lóbulo superior izquierdo. Parénquima pulmonar sin focos de condensación. Pequeños nódulos pulmonares bilaterales (al menos siete), de hasta 5 mm, el mayor de ellas en relación a la cisura menor. Superficies pleurales normales, sin derrame. Aorta torácica de arteria pulmonar de calibre conservado. No se observan evidentes defectos de llene en el territorio vascular pulmonar que sugieran trombos. Aorta torácica de trayecto y calibre conservado. Corazón de tamaño normal. Leve cantidad de líquido pericárdico. No se observan adenopatías hiliares o mediastínicas. Tiroides aumentada levemente volumen. Estructura ósea sin lesiones infiltrativas. Calcificaciones en disco intervertebral de la región inferior.
Impresión diagnóstica: Pequeños nódulos pulmonares inespecíficos, posiblemente incidentales. Se sugiere controlar.